Tomografía computada de tórax

Hallazgos:
Árbol traqueo-bronquial al principal permeable. Leve engrosamiento bronquial difuso. No se observan imágenes de condensación ni nódulos pulmonares mayores de 5 mm. Bandas parenquimatosas de aspecto atelectásico en lóbulo medio, língula y mayores en ambos lóbulos inferiores, estos últimos asociados a leve disminución de volumen. Enfisema centrolobulillar bilateral de predominio en lóbulos superiores. Grandes vasos mediastínicos de calibre y trayecto normales. Placas calcificadas en cayado aórtico. Leve derrame pleural bilateral, algo mayor a izquierda, con espesor de hasta 12 mm. Corazón de tamaño normal. Calcificaciones en el plano valvular aórtico y del anillo mitral. No se identifican adenopatías mediastínicas. Glándula tiroides aumentada tamaño, con nódulos hipodensos de hasta 9 mm. Esófago con contraste en su interior. No se identifica extravasación de contraste en mediastino ni tampoco se definen colecciones. Engrosamiento parietal de esófago distal y aumento de atenuación del tejido adiposo adyacente, posiblemente en contexto postquirúrgico. Esqueleto torácico sin lesión de aspecto destructivo ni infiltrativo evidentes.. Cambios degenerativos de la columna dorsal.

Impresión:
Leve derrame pleural bilateral y bandas atelectásicas bilaterales. Leve enfisema pulmonar. Ateromatosis aórtica. Bocio multinodular.